Informe de TC de tórax

Antecedentes clínicos:
Control de absceso pulmonar. Se encuentra con una serie de tomografías computadas de tórax, la última realizada el 8 de marzo de 2017, para comaparar.

Hallazgos:
Tráquea y bronquios permeables. Colapso parcial del bronquio del lóbulo medio a nivel de su origen. Persiste sin cambios significativos el fibrotórax derecho, con retracción secundaria del hemitórax y parénquima pulmonar atelectásico adyacente. Ya no se identifica la colección líquida el aspecto superior, rodeada por condensación pulmonar, vista en los estudios previos. En el resto del parénquima pulmonar derecho persiste con enfisema y algunas bandas atelectásicas subsegmentarias, sin cambios. Pulmón izquierdo persiste con bandas atelectásicas subsegmentarias lingulares y basales. No se identifica derrame pleural. No se identifican linfonodos mediastínicos aumentados de tamaño. Disminución de tamaño de los linfonodos hiliares derechos, que actualmente miden hasta 9 mm. El resto del estudio no muestra nuevos hallazgos de relevancia que consignar.

Impresión:
Fibrotórax derecho. Resolución de la colección intraparenquimatosa adyacente a la imagen del fibrotórax. Enfisema pulmonar derecho y aelectasias subsegmentarias bilaterales, sin cambios. El resto del estudio sin cambios.